TC DE TÓRAX

HALLAZGOS:
Vía aérea principal permeable. No se observa focos de condensación. Extenso vidrio esmerilado bilateral difuso, mayor de las regiones superiores y medias de los campos pulmonares, en los ápices asociado a engrosamiento septal constituyendo un patrón en "empedrado". Esto se acompaña de múltiples pequeñas imágenes quísticas pulmonares bilaterales, también de predominio central. Algunas bandas parenquimatosas gruesas bibasales asociadas a bronquiectasias por tracción periféricas en lóbulo medio, lóbulo inferior derecho y, en menor medida, en el lóbulo inferior izquierdo. Leve derrame pleural bilateral. Dilatación del tronco de la arteria pulmonar, mide 39 mm. Calcificaciones parietales aórticas. Corazón de tamaño normal. Calcificaciones en arterias coronarias, no se observa derrame pericárdico. Linfonodos mediastínicos levemente aumentados de tamaño, el mayor paratraqueal inferior derecho de 14 mm de eje menor. No se observa lesiones óseas de carácter agresivo.

IMPRESIÓN:
Compromiso pulmonar difuso, según lo descrito, con predominio de vidrio esmerilado, posiblemente de origen inflamatorio - infeccioso. Considerar entre los diagnósticos diferenciales infección por germen oportunista e infección viral. Signos de hipertensión pulmonar. Pequeñas adenopatías mediastínicas. Leve derrame pleural bilateral. Algunos cambios fibróticos pulmonares bibasales. Ateromatosis aortocoronaria.